Informe de TC de tórax

Hallazgos:
Tráquea y bronquios principales permeables. Disminución de opacidades en vidrio esmerilado y de tenues opacidades reticulares bilaterales de distribución peribroncovascular y periférica de predominio basal, asociadas a algunas bronquiectasias por tracción basales. Patrón en mosaico bilateral. No se observa panal. No han aparecido nuevas alteraciones en la arquitectura pulmonar. No se observan imágenes de condensación ni nódulos sospechosos. Enfisema centrolobulillar aislado. Nódulos calcificados derechos de 2 mm (imagen 129 y 275), benignos. Linfonodo en cisura mayor derecha. No se observa derrame pleural. Corazón de tamaño normal. Pericardio sin alteraciones. Grandes vasos mediastínicos de trayecto y calibre normal. Ateromatosis aórtica calcificada. No se observan linfonodos mediastínicos mayores de 10 mm. Esqueleto torácico sin lesiones traumáticas ni destructivas. Tiroides aumentada de tamaño con nódulos a derecha.

Impresión:
Disminución de opacidades pulmonares bilaterales en comparación con estudio previo. Bocio nodular.